Hallazgos: Se obtiene contraste adecuado de la arteria pulmonar y sus ramas salvo las ramas segmentarias de los lóbulos inferiores, los cuales no se contrastaron por adquisición precoz. Las ramas con contraste no se identifica defecto de llene sugerente de trombo. El tronco de la arteria pulmonar se observa de calibre normal. En ambos pulmones se observa opacidades en vidrio esmerilado y septos engrosados, compatibles con congestión pulmonar secundaria a falla cardíaca. Derrame pleural derecho de leve a moderada cuantía. Imagen de trombo en el vértice del ventrículo derecho. Linfonodos mediastínicos aumentados de tamaño. Ateromatosis cálcica.
Impresión: Examen negativo para tromboembolismo pulmonar sin poder descartar su presencia en ramas segmentarias de los lóbulos inferiores. Trombo en ventrículo derecho. Signos de congestión pulmonar.